Hallazgos:
Árbol traqueo-bronquial principal permeable. Secreciones bronquiales. Engrosamiento bronquial y bronquiolar bilateral. Sin imágenes de condensaciones. Algunas opacidades centrolobulillares y en vidrio esmerilado de predominio en ambos lóbulos superiores. Leve enfisema centrolobulillar y paraseptal. Nódulo sólido de 3 mm en el segmento medial del lóbulo medio (imagen 221, serie 1). Dos nódulos sólidos de 6 mm en el segmento anterior del LSI (imagen 141 y 146, serie 1). Dos nódulos subpleurales de 4 mm y 5 mm en segmento posterior del LSD (imagen86, serie 1) y en el segmento anterior del LSI (imagen 120, serie 1). Superficie pericárdica sin alteraciones. Corazón de tamaño normal. Grandes vasos mediastínicos de calibre y trayecto normales. Placas de ateroma en la pared aórtica. No se observa linfonodos mediastínicos aumentados de tamaño. Esqueleto torácico sin lesiones destructivas ni infiltrativas.

Impresión:
Pequeños nódulos pulmonares de naturaleza indeterminada. Enfisema pulmonar. Signos tomográficos de bronquiolitis respiratoria.